Informe de TC de tórax

Descripción de hallazgos:
Tubo endotraqueal con extremo distal en bronquio fuente derecho. Tubos de drenaje mediastínicos y pleural izquiedo, ingresando vía subxifoidea, sin cambios. Sonda enteral con extremo distal infradiafragmático. Catéter venoso subclavio derecho y catéteres de ECMO, sin cambios de posición. Leve disminución de los extensos focos de relleno alveolar, principalmente en LSD y segmento anterior del LID. También han disminuido levemente en el LSI. Atelectasias bibasales sin cambios. Derrame pleural bilateral, de leve menor cuantía. Corazón de tamaño conservado, con similar hemopericardio. Aumento de densidad y contenido líquido en el mediastino superior. Grandes vasos mediastínicos de calibre normal. El extenso hematoma intra-intermuscular, profundo al pectoral mayor izquierdo, es de similar tamaño. Prótesis valvular mitral, electrodos de estimulación epicárdicos, suturas de esternotomía y corchetes metálicos en piel, sin cambios. Resto del examen sin cambios significativos que consignar.